Hallazgos: Árbol traqueo-bronquial principal permeable. Densidades irregulares apicales bilaterales, asociadas a atelectasia parcial del segmento posterior de lóbulo superior derecho. Calcificaciones en el ápice pulmonar derecho. Atelectasias subsegmentarias bibasales. Nódulo sólido espiculado de 7 mm en el segmento superior del lóbulo inferior derecho (imagen 61). Otros nódulos en el mismo segmento principalmente subpleurales. No se observan focos de condensación. No se observa engrosamiento ni derrame pleural. Tampoco signos de neumotórax. Corazón de tamaño normal. No se observa engrosamiento ni derrame pericárdico. Grandes vasos mediastínicos de trayecto y calibre normales. Ateromatosis calcificada de la aorta abdominal. Linfonodos calcificados en mediastino. No se identifican adenopatías hiliares ni mediastínicas. Parrilla costal sin lesiones traumáticas ni infiltrativas evidentes.
Impresión diagnóstica: Densidades irregulares apicales bilaterales de aspecto cicatricial, que a derecha se asocian a atelectasia parcial del lóbulo superior derecho y calcificaciones, que se debe controlar. Nódulo sólido sospechoso en lóbulo inferior derecho. Ateromatosis calcificada de la aorta abdominal.